Informe de TC de tórax
Descripción de hallazgos: Árbol traqueobronquial principal permeable, lobectomía inferior izquierda sin evidencia de proliferación en el muñón. Pulmones adecuadamente insuflados, con insuflación compensatoria del lóbulo superior izquierdo. En el lóbulo superior derecho se observa nódulos menores a 4 mm (imagen 94,98, 113). En el pulmón izquierdo se identifica un nódulo de 6 mm (imagen 171) y un nódulo parcialmente calcificado de 4 mm (imagen 192). Los nódulos descritos no presenta cambios significativos y no se observan nuevas nódulos. Pequeñas bulas aisladas, probablemente manifestación de enfisema. No se observa derrame pleural ni neumotórax. Superficies pleurales y pericardio sin alteraciones. Corazón de tamaño normal. Grandes vasos mediastínicos de trayecto y calibre normales, con calcificaciones en el cayado aórtico. No se demostró adenopatías mediastínicas. Mínima cantidad de líquido en el espacio postneumonectomía inferior izquierdo. Esqueleto torácico sin lesiones traumáticas ni infiltrativas evidentes.
Impresión diagnóstica: Nódulos sólidos de aspecto indeterminado, sin cambios.